TC de tórax
Hallazgos: Tráquea y bronquios principales permeables. No se observan focos de condensación pulmonar. No se observa derrame pleural ni neumotórax. Corazón de tamaño normal. No se observa adenopatías mediastínicas. Aorta y ramas principales permeables. No se observa la vena cava inferior. Dilatación de la vena ácigos por continuación colateral a través de ésta. Pequeñas densidades reticulares del segmento posterior del lóbulo superior derecho, sin cambios respecto a examen previo de noviembre del 2009. Aorta y arteria pulmonar de calibre normal.